Descripción de hallazgos:
Artefacto de movimiento respiratorio y cardiaco, que degrada la calidad de la imagen. Adecuado contraste de arteria pulmonar y ramas principales. No se observa defectos de llene sugerentes de trombos. El tronco de la arteria pulmonar es de calibre normal. Cámaras cardíacas de tamaño normal, con una relación VD-VI menor de 1. Calcificaciones en arterias coronarias. Aorta torácica de calibre conservado, con algunas placas de ateroma parietales. Linfonodos mediastínicos de tamaño normal. No se observa derrame pleural. Vía aérea principal permeable con algunas secreciones en el lumen de la tráquea y fenómenos de impactación mucosa en la vía aérea periférica. Leve engrosamiento bronquial bilateral. No se observan focos de condensación ni nódulos pulmonares sospechosos. Disminución difusa de la densidad hepática, compatible con esteatosis.

Impresión:
Examen sin evidencias de tromboembolismo pulmonar. Ateromatosis coronaria.